TC de tórax

Hallazgos:
Imágenes retráctiles en ambos lóbulos superiores asociado a dilatación bronquial y opacidades nodulares centro lobulillares con morfología de árbol en brote, más destacado en el pulmón derecho. En los lóbulos inferiores se observa también bronquiectasias y retracción en los segmentos superiores y en las regiones basales se visualiza disminución de la densidad del parénquima pulmonar y opacidades nodulares centro lobulillares. Bronquiectasias cilíndricas en el lóbulo medio. Leve neumotórax izquierdo. Bula apical izquierda de 3 cm de diámetro. Leve derrame pleural izquierdo ubicado en la región media de este hemitórax. Tráqueocele derecho. Grandes vasos de configuración normal. Corazón de tamaño normal. Placas calcificadas en la aorta y las arterias coronarias. No se observa derrame pericárdico. Linfonodos hiliares y mediastínicos de tamaño normal.

Impresión:
Secuelas de tuberculosis. Cambios cicatriciales en las regiones superiores de ambos pulmones asociado a bronquiectasias bilaterales. Las opacidades nodulares centrolobulillares corresponden a impactación mucosa de la vía aérea distal o compromiso infeccioso, que incluye la posibilidad de una tuberculosis activa. La disminución de densidad del parénquima en algunas zonas pulmonares plantea un daño crónico de la vía aérea distal Leve derrame pleural izquierdo. Leve neumotórax izquierdo. Bula apical izquierda. Ateromatosis aórtica y de arterias coronarias.